TC de tórax

Hallazgos:
Árbol traqueo-bronquial principal permeable. En ambos campos pulmonares se observa opacidades reticulares y bronquioloectasias por tracción de predominio periférico, sin signos de panalización, sin variación significativa con respecto a examen previo. Mayor disminución de volumen de los lóbulos inferiores. Superficies pleurales y pericardio sin alteraciones. Corazón de tamaño aumentado. Aorta de calibre normal. Puentes aortocoronarios. Grandes vasos mediastínicos de trayecto habitual. El tronco de la arteria pulmonar mide 34 mm, . Arterias pulmonares interlobares de diámetro aumentado. Se observan linfonodos mediastínicos, todos menores a 10 mm de diámetro menor. No se observan lesiones óseas destructivas en el esqueleto torácico. Clips quirúrgicos en mediastino anterior, probablemente de revascularización coronaria. Alambres de cerclaje esternal. Incidentalmente se observa colelitiasis y quistes renales, con quiste renal izquierdo con calcificaciones parietales.

Impresión diagnóstica:
Enfermedad pulmonar difusa fibrosa, con patrón posible UIP, sin cambios significativos respecto a examen de Agosto 2013., pero con mayor disminución de volumen de los lóbulos inferiores. Aumento de diámetro de arterias pulmonares. Cardiomegalia. Ateromatosis calcificada aórtica y coronaria.